Descripción de hallazgos: Árbol traqueo-bronquial principal permeable. Atelectasia subsegmentaria del lóbulo medio. Pulmones sin imágenes de condensación. Bula enfisematosa apical derecha de 22 mm y enfisema paraseptal bilateral en lóbulos superiores. No se observan nódulos sospechosos. Superficies pleurales y pericardio sin alteraciones. Corazón de tamaño normal. Ateromatosis aortica. Grandes vasos mediastínicos de trayecto y calibre normal. No se observan linfonodos mediastínicos aumentados de tamaño. Material de osteosíntesis en cuerpo vertebral de L3. Lesión mixta de patrón permeativo en el 4° arco costal anterior izquierdo, con reacción perióstica y compromiso cortical de características agresivas. Pequeño nódulo hipodenso tiroideo izquierdo. Hernia hiatal por deslizamiento.
Impresión diagnóstica: Lesión ósea de características agresivas costal izquierda, considerar implante secundario. Ateromatosis aortica.